HALLAZGOS: Reservorio de quimioterapia con catéter yugular derecho con extremo distal en vena cava superior. Árbol traqueo-bronquial principal permeable. No se observa imágenes de condensación ni nódulos sospechosos. Cicatrices en los segmentos apical y posterior del lóbulo superior derecho y en el segmento superior del lóbulo inferior ipsilateral con disminución de volumen y algunas calcificaciones, sin cambios. Fino retículo subpleural pulmonar bilateral con escasas bronquiolectasias por tracción, no categórico en examen previo. No se observa panal. Leve enfisema pulmonar paraseptal. Superficies pleurales y pericardio sin alteraciones. Linfonodos mediastínicos e hiliares de hasta 11 mm a nivel subcarinal, sin cambios. Corazón de tamaño normal. Grandes vasos mediastínicos de calibre y trayecto normales. Leve ateromatosis calcificada aórtica. Cambios degenerativos de columna dorsal. No se identifica lesiones infiltrativas ni destructivas evidentes. Cambios degenerativos glenohumerales bilaterales, con engrosamiento de la bursa y calcificaciones de partes blandas.
IMPRESIÓN DIAGNÓSTICA: Cambios de aspecto secuelar pulmonares derechos. Enfermedad pulmonar intersticial difusa leve, con patrón indeterminado. Pequeñas adenopatías hiliares y mediastínicas, estables. Leve ateromatosis calcificada aórtica.